TC de tórax
Descripción de hallazgos: Artefacto por movimiento respiratorio y adquisición en espiración, que disminuye la calidad de imagen. Vía aérea principal permeable. Algunas secreciones traqueales y en bronquio fuente izquierdo. Se ha resuelto el derrame pleural derecho y ha disminuido el derrame pleural izquierdo, actualmente leve, con bolsillo principal en la cisura mayor. Drenaje multipropósito localizado en el receso costovertebral izquierdo. Atelectasia completa del lóbulo inferior izquierdo y parcial del lóbulo inferior derecho y de la língula. No han aparecido focos de condensación. Tiroides con nódulos bilaterales hipodensos. Grandes vasos mediastínicos permeables y de calibre conservado. Corazón de tamaño normal, no se observa derrame pericárdico. Catéter central derecho con extremo distal en vena cava superior. No se observa linfonodos mayores de 10 mm. Leve aumento de densidad de las partes blandas adyacentes a los vasos cervicales derechos, sin identificarse colecciones. Sin lesiones óseas.